TC de tórax

Hallazgos:
Árbol tráqueo-bronquial principal permeable. Grandes vasos mediastínicos de trayecto y calibre normal. Las pequeñas formaciones quísticas pulmonares con contenido aéreo no presentan variaciones. No se observa derrame pleural ni pericardico. No se observa linfonodos mediastínicos aumentados de tamaño. Corazón de tamaño normal.

Impresión:
Control de pequeños quistes pulmonares de aspecto inespecífico, de igual número y similar tamaño con respecto a examen anterior.